Tomografía computada de tórax

Hallazgos:
Tubo endotraqueal con extremo distal a nivel de la carina. Grandes vasos mediastínicos de trayecto y calibre normal. Extenso derrame pleural bilateral, mayor a derecha, asociado a condensación y atelectasia global de ambos lóbulos inferiores y parcial de los segmentos posteriores de los lóbulos superiores. En el parénquima pulmonar restante se observa aumento de grosor del intersticio axial y periférico. Además presentan opacidad difusa en vidrio esmerilado, que resulta difícil precisar si corresponde a ocupación del espacio alveolar o solo manifestación de hipoinsuflación. Corazón aumentado de tamaño, con crecimiento biauricular. Calcificaciones en el plano de la válvula mitral. Adenopatías mediastínicas paratraqueales, paraaórticas derecha y prevasculares. Adenopatía supraclavicular izquierda de 11 mm. Líquido intraabdominal perihepático. Nódulo SSRR izquierdo de 2 cm de diametro

Impresión:
Extenso derrame pleural bilateral asociado a focos de condensación atelectásicos. Signos de edema pulmonar. Crecimiento biauricular y probable valvulopatía mitral. Ascitis.